TOMOGRAFÍA COMPUTADA DE TÓRAX
HALLAZGOS: Vía aérea principal permeable. Discreto engrosamiento de paredes bronquiales. Ascenso del hemidiafragma derecho con disminución de volumen en el lóbulo medio y en el lóbulo inferior. Aumento de atenuación en vidrio esmerilado bilateral con un patrón de atenuación en mosaico sin predominio definido. En los cortes en espiración no se observan hallazgos destacados de atrapamiento aéreo. No se observan signos de fibrosis. No se identifican focos de condensación o nódulos mayores de 4 mm. Superficies pleurales normales. Aorta torácica y arteria pulmonar de calibre conservado. Corazón de tamaño normal. Linfonodos hiliares y mediastínicas sin alteraciones. Cambios degenerativos de columna dorsal. Fractura costal derecha de C6 y C7 con signos de consolidación.
IMPRESIÓN DIAGNÓSTICA: Tenue aumento de atenuación en vidrio esmerilado bilateral con patrón en mosaico que puede estar en contexto de enfermedad intersticial como por ej neumonia intersticial no específica o alveolitis extrínseca. Ascenso del hemidiafragma derecho dado por una paresia o parálisis frénica. Atelectasia pasiva del lóbulo medio y lóbulo inferior derecho.